Informe de TC de tórax

Descripción de hallazgos:
Árbol traqueo-bronquial principal permeable. Pulmones sin imágenes de condensación ni nódulos. Pequeños nódulos calcificados en el segmento apicoposterior del lóbulo superior izquierdo (imagen 118) y pericisural izquierdo (imagen 214), benignos. Superficies pleurales y pericardio sin alteraciones. Corazón de tamaño normal. Grandes vasos mediastínicos de trayecto y calibre normales. Mínima ateromatosis del origen de la arteria carótida común izquierda. Como variante anatómica la arteria vertebral izquierda nace del arco aórtico. No se observa linfonodos mediastínicos aumentados de tamaño. Aumento de tamaño tiroideo, con algunos nódulos hipodensos a izquierda. Esqueleto torácico sin evidencia de lesiones traumáticas ni destructivas.

Impresión diagnóstica:
Examen sin evidencia de diseminación secundaria en el tórax. Mínima ateromatosis carotídea. Nódulos tiroideos izquierdos.